Tomografía computada de tórax
Descripción de hallazgos: Árbol tráqueo-bronquial principal permeable. Pulmones bien insuflados, sin imágenes de condensación. Nódulo de 3 mm en segmento anterior de LSD (Imagen 62), sin cambios con respecto a examen anterior. No se observa derrame pleural. Grandes vasos mediastínicos de trayecto y calibre normal. Corazón de tamaño normal. No se observa linfonodos mediastínicos aumentados de tamaño. Cortes abdominales muestran disminución de la densidad del hígado.
Impresión: Nódulo pulmonar de naturaleza indeterminada, sin cambios con respecto a examen previo. Esteatosis hepatica.